Tomografía computada de tórax
Descripción de hallazgos: Árbol traqueo-bronquial principal permeable. No se observa imágenes de condensación. No se observan nodulos mayores de 4 mm Superficies pleurales y pericardio sin alteraciones. Corazón de tamaño normal. Grandes vasos mediastínicos de trayecto y calibre normales. No se observan linfonodos mediastínicos aumentados de tamaño. Signos degenerativos de cuerpos vertbrales dorsales medios. No se observan lesiones infiltrativa.
Impresión: Examen sin hallazgos significativos.